Informe de TC de tórax
Hallazgos: Árbol traqueo bronquial principal permeable. No se observan focos de condensación ni nódulos pulmonares mayores de 5 mm. Persiste el fino retículo hacia las regiones basales posteriores que disminuye parcialmente en adquisición en prono, de similar magnitud. Leve enfisema pulmonar paraseptal y en menor medida centroacinar, de similar extensión respecto al previo. Superficies pleurales y pericardio sin alteraciones. Corazón de tamaño normal. Ateromatosis aórtica parcialmente calcificada, con placa ateromatosa de contorno irregular en el cayado. No se observa linfonodos mediastínicos mayores a 10 mm. Reservorio de quimioterapia supraclavicular derecho, con extremo distal en vena cava superior. No se observan lesiones óseas traumáticas ni destructivas en el esqueleto torácico.
Impresión diagnóstica: Examen sin evidencia de diseminación intratorácica de primario conocido. Enfisema pulmonar sin cambios. Ateromatosis aórtica con placa de ateroma compleja en el cayado.